TC DE TÓRAX

ANTECEDENTES:
Dolor, diarrea crónica y falla renal.

DESCRIPCIÓN DE HALLAZGOS:
Vía aérea permeable. No se observan focos de condensación ni nódulos sospechosos. Granuloma calcificado en lóbulo superior izquierdo y otro periférico en el lóbulo superior derecho. Leve enfisema y quistes enfisematosos a aislados. Bandas parenquimatosas residuales bibasales. No se observa derrame pleural. Aorta de trayecto y calibre conservado y arteria pulmonar de calibre normal. Cambios quirúrgicos de revascularización miocárdica. Corazón aumentado de tamaño. Linfonodos hiliares y mediastínicos de tamaño normal. Esófago de grosor conservado. Estructura ósea sin lesiones.

IMPRESIÓN:
Leve enfisema pulmonar. Cardiomegalia. Aterosclerosis aórtica y coronaria.